TC DE TÓRAX

HALLAZGOS:
Tráquea y vía aérea central permeable. Pulmones poco insuflados, con opacidades aplanada comprometiendo los segmentos basales de ambos lóbulos inferiores, probablemente atelectásicas. Focos de aumento de la densidad en vidrio esmerilado, peribronquiales en el campo derecho, probablemente en el contexto de edema de reexpansición. Neumotórax derecho de leve cuantía, drenaje pleural derecho que ingresa por vía intercostal y tiene su extremo distal a nivel del plano de la cisura derecha, no en relación con el neumotórax remanente. Las estructuras vasculares del mediastino se encuentran en línea media, la aorta y la arteria pulmonar de calibre normal.

IMPRESIÓN DIAGNÓSTICA:
Neumotórax derecho de leve cuantía. Atelectasias bibasales. Edema por expansión del campo derecho. Drenaje pleural derecho.